Tomografía computada de tórax
Hallazgos: Árbol tráqueo-bronquial principal permeable. Grandes vasos mediastínicos de trayecto y calibre normal. Defecto de llene compatible con trombo a nivel de ramas de los segmentos basales del lóbulo inferior de la arteria pulmonar derecha. No es posible descartar trombos en otros segmentos de la arteria pulmonar por este examen. Opacidades en vidrio esmerilado de predominio periférico en los segmentos posteriores de ambas bases pulmonares. Condensación de base triangular a nivel de la língula. Leve derrame pleural izquierdo. Tres nódulos de hasta 7mm a nivel del lóbulo medio. No se observa linfonodos mediastínicos aumentados de tamaño. Corazón de tamaño normal. No hay signos de sobrecarga ventricular derecha. En los segmentos posteriores del lóbulo hepático derecho se observa lesión ovalada de 38mm que presenta realce nodular periférico.
Impresión diagnóstica: Signos de tromboembolismo pulmonar en ramas segmentarias basales del lóbulo inferior derecho. No es posible descartar trombosis en otros segmentos de la arteria pulmonar por este examen. Opacidades en vidrio esmerilado bibasales. A derecha pudiesen estar en contexto de hemorragia alveolar. Pequeña condensación lingular. Leve derrame pleural izquierdo. Nódulos pulmonares derechos de naturaleza indeterminada. Lesión focal hepática que se sugiere estudiar dirigidamente.